TC de tórax
Hallazgos: Vía aérea principal permeable. Los múltiples nódulos sólidos pulmonares bilaterales de distribución aleatoria han evolucionado de forma variable. Algunos han disminuido de tamaño, por ejemplo, un nódulo pericisural del LSD de 11 mm (imagen 98) previamente media 16 mm, otros en LID de 11 mm (imagen 161) y otro adyacente a la cúpula diafragmática de la lóbulo inferior izquierdo mide 7 mm (imagen 176), también han disminuido de tamaño. Otros nódulos han aumentado de tamaño, a modo de ejemplo dos nódulos localizados en língula (imagen 98) miden 16 y 10 mm, en el examen previo medían 14 y 6 mm. Otro nódulo de 7 mm en LSD presenta similar comportamiento. Ha aumentado el engrosamiento septal periférico y del intersticio peribroncovascular basal derecho. Condensaciones peribroncovasculares en las regiones mediales de los lóbulos superiores, perihiliares y centrales en el lóbulo inferior derecho, con leve retracción del parénquima adyacente. Persiste patrón de atenuación en mosaico pulmonar bilateral con áreas de atrapamiento aéreo. Los conglomerados adenopáticos mediastínicos e hiliares bilaterales han disminuido de tamaño, a modo de ejemplo, el conglomerado subcarinal mide 23 mm de eje menor versus 28 mm en examen previo, determinan similar efecto de masa sobre bronquios fuente y lobares derechos y sobre lasramas de la arteria pulmonar derecha. Persiste el compromiso y efecto de masa sobre el tercio medio del esófago, sin claro plano de clivaje. Persiste invasión de la vena pulmonar inferior derecha. Aumento del derrame pleural derecho, actualmente leve. Ateromatosis calcificada de vasos supraaórticos y aorta. Lóbulo tiroideo derecho aumentado de tamaño, nodular, con extensión al mediastino superior, sin cambios. No se visualiza el lóbulo tiroideo izquierdo. Implante mamario derecho. Hernia hiatal por deslizamiento sin cambios. No ha aparecido lesiones óseas destructivas. Se han hecho evidentes dos lesiones focales hepáticas hipovasculares, de 11 mm en el segmento III y de 12 mm en el segmento VI. Engrosamiento nodular de la glándula suprarrenal izquierda.
Impresión: Compartimento variable de las metástasis nodulares pulmonares. Diminución de tamaño de los conglomerados adenopáticos mediastínicos e hiliares. Derrame pleural derecho leve, algo mayor que en estudio previo. Aparición de focos de condensación mediales bilaterales, pudieran estar en contexto de cambios post radioterapia. Aumento del engrosamiento septal basal pulmonar derecho. Bocio nodular. Hernia hiatal por deslizamiento. Lesiones focales hepáticas de naturaleza indeterminada. Engrosamiento nodular suprarrenal izquierdo. Ateromatosis aórtica.